Tomografía computada de tórax

Hallazgos:
Árbol traqueo-bronquial principal permeable. Se ha resuelto el foco de condensación del lóbulo inferior derecho visualizado en el estudio previo. Persisten algunas atelectasias subsegmentarias de segmentos basales posterior y medio del lóbulo inferior derecho. No se observa nódulos pulmonares. Superficies pleurales y pericardio sin alteraciones. Corazón de tamaño normal. Grandes vasos mediastínicos de trayecto y calibre normales. No se observan linfonodos mediastínicos aumentados de tamaño. Esqueleto torácico sin lesiones.

Impresión:
Resolución del foco de condensación derecho.